Tomografía computada de tórax
Hallazgos: Adecuado contraste de la arteria pulmonar y sus ramas, no se identificaron defectos de llenado que sugieran trombos. Tronco de la arteria pulmonar de calibre normal, mide 24 mm. Corazón de tamaño normal, no se observa derrame pericárdico. No se identifican adenopatías. Nódulo tiroideo izquierdo hipodenso de 13 mm. No se identifica derrame pleural ni neumotórax. Aorta torácica permeable y de calibre normal. Vía aérea principal permeable. No se observa focos de condensación ni nódulos pulmonares de carácter sospechoso. Sin lesiones óseas de carácter agresivo.
Impresión: Sin evidencias de tromboembolismo pulmonar. Nódulo tiroideo izquierdo.